Tomografía computada de tórax

Hallazgos:
Tráquea y bronquios permeables, de calibre conservado. Parénquima pulmonar sin focos de condensación. Nódulo en la cisura menor de 5 mm, sin cambios desde año 2012. Opacidades lineales en el segmento basal anterior derecho, de aspecto residual. No se observa derrame pleural. Placa parcialmente calcificada en el hemitórax izquierdo. Grandes vasos del mediastino de trayecto y calibre normal. Placas de calcio en la pared aórtica. Corazón de tamaño normal. No se observan adenopatías hiliares o mediastínicas. Pequeños nódulos tiroideos bilaterales menores de 10 mm. Cambios degenerativos de columna mayor a nivel T12-L1.

Impresión diagnóstica:
Examen sin hallazgos sugerentes de diseminación de su enfermedad en el tórax